TC DE TÓRAX
HALLAZGOS: Árbol traqueo-bronquial principal permeable. Pulmones adecuadamente insuflados, sin imágenes de condensación. Atelectasias subsegmentarias en ambos lóbulos inferiores. Pequeños nódulos menores de 4 mm, algunos calcificados en segmento lateral del LM y LID. Tenues opacidades centrolobulillares en lobulos superiores. Imagen quística de 7 mm en el LID. Mínimo derrame pleural izquierdo. Pericardio sin alteraciones. Corazón de tamaño normal. Grandes vasos mediastínicos de trayecto normal. Extensa ateromatosis aórtica con varias placas hipodensas irregulares de predominio en aorta descendente y múltiples placas cálcicas en arco aórtico, aorta ascendente y descendente y vasos supraaórticos. Tronco de arteria pulmonar de calibre aumentado, mide 30 mm de diámetro. No se observan linfonodos mediastínicos aumentados de tamaño. A nivel de la emergencia de los vasos supraorticos se observa un nódulo sólido, heterogéneo, con calcificaciones en su interior, de 27 x 34 x 41 mm que impresiona depender del lóbulo tiroideo izquierdo. Esqueleto torácico sin lesiones.
IMPRESIÓN: Mínimo derrame pleural izquierdo. Extensa ateromatosis aórtica y de vasos supraorticos. Aumento de calibre de arteria pulmonar. Bocio nodular parcialmente intratoracico. Bronquiolitis respiratoria y minimo enfisema.